Tomografía computada de tórax
Antecedentes clínicos de Ca de páncreas. Observación tromboembolismo pulmonar. Hallazgos. Se explora dirigidamente el territorio la arteria pulmonar y ramas principales. No se identifican defectos de llene centrales sugerentes de tromboembolismo. Arteria pulmonar de calibre normal, de 21 mm. Tráquea y bronquios de calibre normal, permeables. Hipoinsuflación pulmonar y ascenso diafragmático. Opacidades hipoventilatorias difusa, mayor en ambas bases pulmonares. Bandas atelectásicas subsegmentarias en segmentos de ambos lóbulo lóbulos inferiores. No se identifican lesiones nodulares pulmonares ni áreas de condensación. No se observa derrame pleural. Corazón de tamaño normal. No hay evidencias de derrame pericárdico. Aorta de calibre normal, con pequeñas placas de calcificadas en el cayado. Pequeñas placas en origen de arteria subclavia izquierda, algunas calcificadas, no obstructivas. Restantes tronco vasculares supraaórticos de calibres conservados. No se identifican adenopatías en mediastino. No se observan lesiones óseas destructivas.
Impresión: Examen sin evidencias de tromboembolismo pulmonar. Leve ateromatosis aórtica y de la arteria subclavia izquierda.